TC DE TÓRAX

HALLAZGOS:
Vía aérea central principal permeable. No se identifican imágenes de condensación ni nódulos pulmonares sospechosos. Opacidades lineales bibasales de aspecto atelectásico. Grandes vasos mediastínicos de calibre y trayecto conservados. Superficies pleurales y pericardio sin alteraciones. Corazón de tamaño normal. No se identifican adenopatías mediastínicas ni axilares. Dos pequeñas imágenes líticas de 3 y 4 mm en cuerpos vertebrales dorsales de T4 yT6 respectivamente, indeterminadas. Resto del esqueleto torácico sin lesiones agresivas evidentes.

IMPRESIÓN:
Dos pequeñas imágenes líticas en cuerpos vertebrales dorsales, no caracterizables por este método. Resto del examen sin evidencias de diseminación.